Tomografía computada de tórax
Hallazgos: Tubo endotraqueal con extremo distal en la emergencia del bronquio fuente derecho. Sonda enteral en esófago. Árbol tráqueo-bronquial principal permeable. Grandes vasos mediastínicos de trayecto y calibre normal. Pulmones bien insuflados. Pequeño foco de condensación en el segmento superior del lóbulo inferior izquierdo que obstruye el lumen del bronquio segmentario y se asocia a atelectasia de este segmento. Regresión de las imágenes de condensación de TAC previa Regresión total del derrame pleural. No se observa neumotorax No se observa linfonodos mediastínicos aumentados de tamaño. Corazón de tamaño normal. Elementos de osteosíntesis en la columna dorsal
Impresión: Regresión total del neumotórax y derrame pleural. Pequeña consolidación y atelectasia del segmento superior del lóbulo inferior izquierdo. Regresión de las imágenes de condensación descritos en examen previo. Tubo endotraqueal en la emergencia del bronquio fuente derecho.